Informe de TC de tórax

Descripción de hallazgos:
Vía aérea principal permeable. Fenómenos atelectásicos en língula y en lóbulos inferiores. Nódulos pulmonares sólidos y subsólidos en ambos campos pulmonares. Destacan los siguientes: Nódulo periférico del segmento posterior del lóbulo superior derecho, de 10 mm. Nódulo mixto de 9 mm en el segmento superior del lóbulo inferior derecho. . Nódulo mixto de 9 mm en el segmento basal posterior del lóbulo inferior izquierdo. No se observa derrame pleural ni neumotórax. Pequeños engrosamientos pleurales nodulares focales en el lóbulo inferior izquierdo, inespecíficos. Grandes vasos mediastínicos de trayecto y calibre conservados. Corazón de tamaño conservado. Linfonodos paracardíacos derechos de hasta 13 mm. Catéter subcutáneo en pared torácica anterior con extremo intraabdominal.

Impresión:
Nódulos pulmonares sólidos y subsólidos de naturaleza indeterminada. Adenopatías paracardiacas derechas.